TC de tórax

Descripción de hallazgos:
Examen técnicamente adecuado, con buena opacificación de la arteria pulmonar y sus ramas. Defectos de llene en las ramas de la arteria pulmonar derecha para el segmento anterior del lóbulo superior derecho, rama para el lóbulo medio, y ramas lobar y segmentarias del lóbulo inferior derecho, compatibles con trombos de aspecto agudo. Tronco de la arteria pulmonar de 27 mm de diámetro. Cámaras cardiacas de tamaño conservado, con relación VD/VI < 1. Grandes vasos mediastínicos sin alteraciones. Como variante anatómica se identifica un tronco bovino. No se observan linfonodos mediastínicos aumentados de tamaño. Superficies pleurales y pericardio sin alteraciones. Árbol traqueo-bronquial principal permeable. Pulmones adecuadamente insuflados, sin imágenes de condensación ni nódulos mayores de 4 mm. Esqueleto torácico sin lesiones traumáticas ni infiltrativas.

Impresión diagnóstica:
Hallazgos compatibles con tromboembolismo pulmonar agudo de ramas lobares y segmentarias de la arteria pulmonar derecha, sin signos de hipertensión pulmonar ni sobrecarga del ventrículo derecho,